Antecedentes: Cáncer de colon etapa IV. Se compara con TC de tórax del 13-09-2019.
Hallazgos: Árbol traqueo-bronquial principal permeable. No se observa focos de condensación. Nódulos y masas pulmonares bilaterales, algunos de ellos cavitados, sin variaciones significativas tanto en número como en tamaño respecto a estudio previo. No se observa derrame pleural. Corazón de tamaño normal. Superficie pericárdica sin alteraciones. Grandes vasos mediastínicos de trayecto y calibre conservados. Linfonodos mediastínicos de tamaño normal, sin cambios respecto a estudios previos. No se observan lesiones óseas destructivas en el esqueleto torácico Reservorio quimioterapia pectoral izquierdo con extremo distal del catéter en aurícula derecha. Resto sin cambios.
Impresión diagnóstica: Control de nódulos y masas pulmonares bilaterales sin cambios respecto a estudio previo.